TOMOGRAFÍA COMPUTADA DE TÓRAX

HALLAZGOS:
Árbol tráqueo-bronquial principal permeable. Esófago dilatado, con nivel hidroaereo, se observa una masa con densidad de partes blandas en el esófago distal y que protuye hacia el lumen produciendo estenosis a este nivel. Se observa importante engrosamiento parietal gástrico a nivel de la curvatura menor. Grandes vasos mediastínicos de trayecto y calibre normal. Calcificaciones parietales aórticas. Defecto de llene segmentario en el lóbulo inferior derecho compatible con embolía. Hay un defecto de llene también en vena yugular izquierda, marginal que posiblemente corresponda a un trombo. Pulmones bien insuflados, sin imágenes de condensación. Al menos 4 nódulos sólidos en el LII, el mayor de ellos de 7 mm. Leve esnfisema pulmonar No se observa derrame pleural. Adenopatías paraesofágicas y retrocrurales de hasta 21 mm. Corazón de tamaño normal. Leve derrame pericárdico. No observo lesiones a nivel del esqueleto torácico.

IMPRESIÓN DIAGNÓSTICA:
Lesión neoplásica a nivel del tercio distal del esófago y curvatura menor gástrica asociado a adenopatías mediastínicas. Nódulos pulmonares de naturaleza indeterminada, el mayor de 7 mm a izquierda. Leve enfisema pulmonar. Signos de TEP segmentario derecho. Posible trombo marginal en la vena yugular izquierda. Ateromatosis aortica